Informe de TC de tórax

Hallazgos:
Árbol tráqueo-bronquial principal permeable. El segmento cervical de la tráquea está desplazado hacia la izquierda por el lóbulo derecho de la tiroides. Grandes vasos mediastínicos de trayecto y calibre normal. Calcificaciones de aorta torácica y en la emergencia de vasos cervicales. Pulmones bien insuflados, sin sombras de condensación. Se observa al menos 16 nódulos de 3 a 4 mm en ambos pulmones. No se observa linfonodos mediastínicos aumentados de tamaño. Corazón de tamaño normal. Signos de degenerativos de espacios intervertebrales y discos de columna dorsal.

Impresión:
Examen negativo para foco neoplásico pulmonar. Ateromatosis cálcica de la aorta torácica. Bocio desplazando tráquea.